TOMOGRAFÍA COMPUTADA DE TÓRAX
HALLAZGOS: Examen técnicamente adecuado, con buena opacificación de la arteria pulmonar y sus ramas. No se observan defectos de llene en el árbol arterial pulmonar compatibles con trombos. Tronco de la arteria pulmonar de 25 mm de diámetro. Cámaras cardiacas de tamaño conservado, con relación VD/VI < 1. Grandes vasos mediastínicos sin alteraciones. Adenopatías cervicales bajas y paratraqueales superiores, con centro hipodenso, de hasta 22 mm. Superficies pleurales y pericardio sin alteraciones. Árbol traqueo-bronquial principal permeable. Pulmones adecuadamente insuflados. Foco de condensación en el segmento medial del lóbulo medio derecho, asociado a algunas opacidades en vidrio esmerilado, nódulos centrolobulillares e imágenes de árbol en brote, además se observan múltiples nódulos centrolobulillares e imágenes de árbol en brote en los segmentos anterior y posterior del lóbulo superior derecho. Esqueleto torácico sin lesiones traumáticas ni infiltrativas evidentes.
IMPRESIÓN DIAGNÓSTICA: Examen sin evidencias de tromboembolismo pulmonar. Foco de condensación en el lóbulo medio asociado a opacidades nodulares y en árbol en brote en el lóbulo superior derecho, como signo de bronquilitis. Adenopatías cervicales de aspecto inespecífico.